Hallazgos:
Se obtuvo adecuada representación de tronco y ramas de arteria pulmonar, el tronco de la arteria pulmonar es de calibre normal, se demuestra adecuada permeabilidad hasta nivel subsegmentario. Aorta torácica de calibre normal. Corazón de tamaño normal. No observo derrame ni engrosamiento del pericardio. No hay adenopatías mediastínicas. Vena cava superior e inferior permeables. Los cortes incluyen abdomen muestran un nódulo supra renal izquierdo, cuya densidad aproximada es de 6 UH, mide 17 mm. Se observa una calcificación de 16 mm en el plano de pleura diafragmática izquierda.

Impresión:
Sin evidencias de tromboembolismo pulmonar actual. Nódulo supra renal izquierdo compatible con adenoma. Calcificación del plano pleural diafragmático izquierdo.